INFORME DE TC DE TÓRAX

DESCRIPCIÓN DE HALLAZGOS:
Árbol tráqueo-bronquial principal permeable. Grandes vasos mediastínicos de trayecto y calibre normal. Pulmones bien insuflados, sin imágenes de condensación. Nódulo de 4mm, en segmento anterior del LSI. Dos nódulo de 2mm, en segmento lingular superior. Nódulo de 3 mm, en segmento lateral del lóbulo medio. Pequeñas bandas atelectásicas en segmentos basales posteriores de lóbulos inferiores. No se observa derrame pleural. No se observa linfonodos mediastínicos aumentados de tamaño. Corazón de tamaño normal. Esqueleto torácico sin lesiones.

IMPRESIÓN DIAGNÓSTICA:
Pequeños nódulos bilaterales (de hasta 4 mm), de naturaleza indeterminada.